TC DE TÓRAX
HALLAZGOS: Árbol tráqueo-bronquial principal permeable. Leve engrosamiento difuso de las paredes bronquiales. Lóbulo de la vena ácigos, como variante anatómica. Atelectasias subsegmentarias bibasales. Opacidad nodular focal periférica de bordes irregulares, con broncograma aéreo, ubicada en el segmento posterior del lóbulo superior derecho, cuya mayor dimensión está en el plano coronal, mide 17 mm y no ha variado significativamente respecto a estudio previo. Superficies pleurales sin alteraciones. No se observa derrame pleural. Corazón de tamaño normal. Pericardio fino. Grandes vasos mediastínicos de trayecto y calibre conservados. No se observa linfonodos mediastínicos aumentados de tamaño. No se observa lesiones óseas traumáticas ni infiltrativas. Pequeño nódulo parcialmente calcificado de 6 mm mamario izquierdo.
IMPRESIÓN: Opacidad pulmonar focal persistente del lóbulo superior derecho, sospechosa de una lesión neoplásica.